Tomografía computada de tórax

Descripción de hallazgos:
Examen técnicamente adecuado, con buena opacificación de la arteria pulmonar y sus ramas principales, sin artefactos de movimiento significativos. No se observan defectos de llene en el árbol arterial pulmonar compatibles con trombos. Tronco de la arteria pulmonar de calibre normal, mide 21 mm de diámetro. Cámaras cardiacas de tamaño conservado, con relación VD/VI menor a 1. Aorta y vasos supraaórticos de calibre y trayecto conservados. No se observan linfonodos mediastínicos mayores de 10 mm de diámetro menor. Leve derrame pericárdico. Superficies pleurales sin alteraciones. Árbol traqueo-bronquial principal permeable. Persisten signos de fibrosis con retículo intralobulillar, bronquiectasias y bronquiolectasias por tracción, e imágenes de panal de predominio subpleural y con gradiente ápicobasal, sin cambios significativos. Leve enfisema paraseptal apical bilateral. Múltiples fracturas costales.

Impresión:
Examen sin evidencias de tromboembolismo pulmonar. Enfermedad pulmonar intersticial con signos de fibrosis, de similar extensión. Leve enfisema paraseptal bilateral sin cambios respecto a examen previo. Múltiples fracturas costales.